TOMOGRAFÍA COMPUTADA DE TÓRAX

HALLAZGOS:
Árbol tráqueo-bronquial principal permeable. Grandes vasos mediastínicos de trayecto y calibre normales, con calcificaciones parietales aorticas. El tronco de la arteria pulmonar mide 3,3 cm. Pulmones moderadamente insuflados, con patrón de atenuación en vidrio esmerilado con áreas de respeto, asociado a engrosamiento septal interlobulillar, lo que le da apariencia en mosaico. No se observan imágenes sugerentes de condensación Leve derrame pleural bilateral. Adenopatías mediastinicas de hasta 15 mm. Corazón aumentado de tamaño en forma difusa. Leve derrame pericárdico.

IMPRESIÓN:
Opacidad en vidrio esmerilado asociado a engrosamiento septal. Considerar como primera posibilidad edema pulmonar. Se sugiere controlar. Signos sugerentes de hipertensión pulmonar, caracterizados por cardiomegalia asociada a leve derrame pericárdico y aumento de calibre de arteria pulmonar. Ateromatosis aórtica.